Descripción de hallazgos: Árbol traqueo-bronquial principal permeable, con atelectasia prácticamente completa del pulmón derecho, determinada por extenso derrame pleural asociado a discreto engrosamiento concéntrico y realce pleural con protrusión sacular de parte del contenido pleural a través del primer espacio intercostal de la pared torácica en situación paraesternal derecha, con erosión del contorno posterior de la segunda costilla.Leve desviación del mediastino a la izquierda. No se observa derrame pleural izquierdo. No hay derrame pericárdico. No se observa neumotórax. Tenues focos parchados de vidrio esmerilado en el lóbulo superior izquierdo. Nódulo calcificado basal izquierdo. No se observan nódulos de aspecto sospechoso en el parénquima pulmonar expandido. Aumento de tamaño de la aurícula izquierda, asociado a calcificaciones en plano valvular mitral. Grandes vasos mediastínicos de trayecto y calibre normales. Linfonodo subcarinal calcificado de 9 mm. Adenopatia pericardiofrénica derecha de 7 mm. Lesión focal hepática hipovascular, heterogénea, en el margen posterior del segmento hepático VI, de 14mm.
Impresión diagnóstica: Extenso derrame pleural derecho que determina atelectasia pasiva del pulmón ipsilateral asociado a engrosamiento concéntrico pleural, de naturaleza indeterminada. Considerar dentro del diagnostico diferenciales un origen neoplásico, otra posibilidad es TBC. Focos de vidrio esmerilado a izquierda que impresionan de origen inflamatorio-infeccioso. Lesión focal hepática, inespecífica.